TOMOGRAFÍA COMPUTADA DE TÓRAX

DESCRIPCIÓN DE HALLAZGOS:
Cambios postquirúrgicos de esofagectomía y elevación de estómago, sin evidencia de complicación actual. No observo adenopatías ni masas mediastínicas. Tráquea y grandes bronquios permeables, parénquima pulmonar bien expandido. Nódulo ovalado de 4 x 8 mm en lóbulo inferior derecho (imagen 149), que ha disminuido de tamaño respecto a estudio previo. Opacidad nodular de 3 mm en lóbulo inferior derecho (imagen 169), no evidente en estudio previo. No observo derrame pleural, ni en pericardio. Corazón y grandes vasos mediastino de calibre y trayecto normal. No se demostró lesiones óseas sospechosas.

IMPRESIÓN:
Nódulo pulmonar derecho de leve menor tamaño. Pequeña opacidad nodular en el campo pulmonar derecho no evidente en estudio previo. Resto sin cambios.